Hallazgos: Arteria pulmonar adecuadamente contrastada, de calibre normal. No se observan defectos de llene en ramas principales y segmentarias. Defecto en rama subsegmentaria basal posterior derecha compatible con tromboembolismo pulmonar. Corazón de tamaño normal con relación VD-VI menor de 1. Aorta de calibre conservado, permeable. Adenopatías paraesofagica posterior, supraclaviclavicular y yugulares inferiores izquierdas que miden hasta 25 mm de diámetro mayor. Tráquea y bronquios principales permeables. No se observan focos de condensación ni compromiso intersticial pulmonar. No se observa derrame pleural ni pericárdico.
Impresión: Hallazgos compatibles con tromboembolismo pulmonar subsegmentario basal posterior derecho. Adenopatías mediastínicas y cervicales.